TOMOGRAFÍA COMPUTADA DE TÓRAX
HALLAZGOS: Árbol tráqueo-bronquial principal permeable, sin imágenes endoluminales. Grandes vasos mediastínicos de trayecto y calibre normal. Condensación y atelectasia de los segmentos superior, basal posterior y basal lateral del lóbulo inferior derecho. Condensación y atelectasia de segmento anterior del lobulo superior izquierdo Condensación y atelectasia de todo el lóbulo inferior izquierdo, con ocupación del lumen del bronquio lobar por secreciones. Disminución del neumotórax izquierdo con reexpansión y ascenso del segmento lingular. Derrame pleural izquierdo de leve cuantía, con densidad similar al agua. No se observa linfonodos mediastínicos aumentados de tamaño. Corazón de tamaño normal. Fracturas de arcos laterales de 3° a 7° costillas izquierdas, y arcos posteriores de las 6°, 8° y 10° del mismo lado. Tubo pleural en el vertice del hemitórax izquierdo.. Línea venosa yugular derecha con extremo distal en aurícula derecha. Enfisema de partes blandas de pared torácica inferior izquierda.
IMPRESIÓN: Hidroneumotórax izquierdo de menor cuantía en comparación a examen previo, con reexpansión del segmento lingular. Atelectasia ambos lóbulos inferiores Fracturas costales izquierdas.